Informe de TC de tórax

Hallazgos:
Árbol traqueo-bronquial principal permeable. Nódulo de 9 mm en segmento posterior del lóbulo superior derecho (imagen 124), sin cambios. Nódulo de 7 mm en segmento anterior del lóbulo superior derecho (imagen 203), sin cambios. Nódulo de 8 mm en la língula adosado a un vaso (imagen 232), también sin cambios significativos. Nódulo de 3 mm en segmento posterior de lóbulo superior derecho (imagen 136), antes medía 2 mm. Nódulo de 4 mm en segmento basal lateral del lóbulo inferior derecho (imagen 324), antes medía 2 mm No han aparecido otros nódulos pulmonares. No se observa focos de condensación. Cambios residuales pulmonares basales izquierdos, sin cambios. No se observa derrame pleural. No se observa derrame pericárdico. Corazón de tamaño normal. Grandes vasos mediastínicos trayecto calibre normales. Ateromatosis cálcica de la aorta, vasos supraaórticos y arterias coronarias. Linfonodos mediastínicos menores de 10 mm. Esqueleto torácico sin lesiones traumaticas ni infiltrativas. Foco pequeño esclerótico del cuarto arco costal anterior derecho, posiblemente foco de enostosis.

Impresión:
Nódulos pulmonares bilaterales, uno del LID de mayor tamaño que en estudio previo.